TC DE TÓRAX
HALLAZGOS: Tráquea y bronquios fuentes se observan permeables de calibre conservado y disposición habitual. Aorta ascendente y arco aortico de calibre normal. A nivel del istmo se observa una estenosis del lumen aórtico en un segmento no mayor a 3 mm. No se identifica medio de contraste en ese segmento, lo que sugiere una interrupción completa del lumen a ese nivel. Hacia distal, la aorta descendente se contrasta a través de una red de colaterales alimentada por las arterias mamarias e intercostales. Corazón aumentado de tamaño con dilatación de cavidades izquierdas e hipertrofia del ventrículo izquierdo. Campos pulmonares bien insuflados y adecuadamente expandidos no identificándose imágenes de relleno alveolar, tampoco derrame pleural ni neumotórax. Vasos supraaórticos de disposición y calibre normal. No se observan signos de neumotórax.
IMPRESIÓN: Interrupción aortica a nivel del istmo con desarrollo de circulación colateral hacia aorta descendente. Cardiomegalia con aumento del volumen de las cavidades izquierdas e hipertrofia ventricular.